Tomografía computada de tórax
Hallazgos: Pulmones hipoinsuflados. Vía aérea principal permeable. No se observan focos de condensación ni nódulos sospechosos. Pequeños nódulos pulmonares bilaterales calcificados, benignos. No se identifica derrame pleural ni pericárdico. Corazón de tamaño normal. Grandes vasos mediastínicos de calibre normal, permeables. Calcificación valvular aórtica y ateromatosis aórtica. Adenopatía hiliar derecha de 26 mm, con tenue hiperrealce. No se observan linfonodos mediastínicos mayores de 10 mm. Lesión litica del arco posterior de la septima costilla izquierda con gran componente de partes blandas con realce heterogéneo de medio de contraste. Alcanza un diámetro de 61 mm y compromete la apófisis transversa ipsilateral T7. Hacia medial contacta el pedículo T7; hacia anterior contacta la aorta torácica descendente; hacia lateral invade la grasa extrapleural y la pleura mediastínica; hacia posterior invade el músculo erector de la columna; y hacia cefálico contacta la apófisis transversa T6. Lesión esclerótica de 5 mm en el aspecto posterior de la sexta costilla derecha, de aspecto no agresivo. Vía yugular derecha con extremo distal en vena cava superior. Defecto de llene de 5 mm en el aspecto distal de la vena yugular interna derecha adosado al cateter. Tiroides levemente aumentada de tamaño, con nódulo con hiperrealce en el lóbulo derecho de 13 mm. Hernia hiatal de 32 mm.
Impresión: Lesión lítica costal izquierda y adenopatía hiliar derecha, compatibles con metástasis. Trombo no oclusivo pericatéter en el aspecto distal de la vena yugular interna derecha. Esclerosis de la valvula aórtica. Bocio nodular. Pequeña hernia hiatal.